TC de tórax
Descripción de hallazgos: Tráquea y bronquios principales permeables y de calibre normal. Persisten múltiples adenopatías mediastínicas, dispuestas en conglomerados, pero que han disminuido significativamente de tamaño respecto a examen previo. No se observa compromiso de las estructuras vasculares del mediastino. Las adenopatías hiliares prácticamente han desaparecido. Conglomerados de nódulos pulmonares de distribución perilinfática bilaterales, especialmente en língula y lóbulo inferior izquierdo, asociados a leve engrosamiento septal, no visibles en TC previa. Leve engrosamiento peribroncovascular perihiliar bilateral, menor que en examen previo. No se observan imágenes de condensación. Leve derrame pleural bilateral residual , mayor a izquierda. Aorta torácica y tronco supraaórticos de calibre normal, con placas de ateromas calcificadas parietales. Corazón de tamaño normal, sin derrame pericárdico. Reservorio de quimioterapia con catéter yugular derecho con extremo distal en vena cava superior.
Impresión: Control de quimioterapia. Adenopatías mediastínicas, concordantes con diagnóstico de referencia, de menor tamaño que en examen previo. Nódulos pulmonares bilaterales de distribución perilinfática, que podrían corresponder a compromiso pulmonar secundario a linfoma. En el diagnostico diferencial considerar reacción tipo sarcoidea. Leve derrame pleural bilateral. Ateromatosis aórtica.